Informe de TC de tórax

Descripción de hallazgos:
Árbol tráqueo-bronquial principal permeables. No se observa focos de condensación. Algunas bandas atelectásicas en ambas bases pulmonares. A derecha se identifica 4 nódulos menores de 5 mm, tres de ellos ubicados en el segmento lateral del lóbulo medio y uno en el segmento basal posterior del lóbulo inferior. A izquierda, se identifican 4 nódulos menores de 5 mm, dos en el segmento basal lateral del lóbulo inferior, uno en el ántero-medial del lóbulo inferior y otro en el segmento anterior del lóbulo superior. No se observa derrame pleural ni pericárdico. Adenopatías hiliares bilaterales de hasta 12 mm. Adenopatías paratraqueal derecha de hasta 11 mm. Algunas adenopatías paraesofágicas, y una mamaria interna baja derecha de 8 mm. Múltiples adenopatías cervicales, supraclaviculares y axilares bilaterales de hasta 16 mm de diámetro menor. Grandes vasos mediastínicos de calibre normal. Cámaras cardíacas de tamaño conservado.

Impresión:
Nódulos pulmonares bilaterales de naturaleza indeterminada. Adenopatías hiliares bilaterales, mediastínicas, cervicales, supraclaviculares y axilares bilaterales.